Tomografía computada de tórax

Descripción de hallazgos:
Examen limitado por artefacto de movimiento de la paciente. Árbol traqueo-bronquial principal permeable. Pulmones adecuadamente insuflados, sin imágenes de condensación ni nódulos. Se observan en ambos campos pulmonares múltiples imágenes de aspecto quísticas de hasta 15 mm, distribuidos al azar. No se observa dilatación de la vía aérea distal ni engrosamiento peribronquial. Superficies pleurales y pericardio sin alteraciones. Grandes vasos mediastínicos de trayecto normal. Aumento del calibre de la arteria pulmonar, mide 32 mm. Linfonodos mediastínicos de tamaño normal. Corazón aumentado de tamaño.

Impresión diagnóstica:
Signos de hipertensión pulmonar. Leve Cardiomegalia. Pequeñas imágenes de aspecto quísticas, de escasa cuantia, en ambos campos pulmonares, inespecíficas.